TC de tórax
Descripción de hallazgos: Árbol traqueo-bronquial principal permeable. No se observan focos de condensación. Nódulo pulmonar lobulado de 9 mm en segmento lateral de lóbulo medio, de carácter inespecífico. Nódulo de 3 mm en el lóbulo inferior izquierdo (imagen 173). Opacidad nodular de 8 mm basal derecho adyacente a la superficie diafragmática (imagen 263). Nódulos calcificados hasta 4 mm en pulmón derecho. Pequeños quistes enfisematosos aislados. Superficies pleurales y pericardio sin alteraciones. Corazón de tamaño normal. Grandes vasos mediastínicos de trayecto y calibre normales. Placas de ateroma en la pared aórtica de superficie irregular, de hasta 6 mm de grosor. No se observan linfonodos mediastínicos aumentados de tamaño. Esqueleto torácico sin lesiones traumáticas ni infiltrativas evidentes.
Impresión diagnóstica: Pequeños nódulos pulmonares inespecíficos. Ateromatosis aortica.